TC DE TÓRAX

HALLAZGOS:
Aorta torácica de calibre y trayecto conservados, no se observan placas de ateromatosis, tampoco signos de disección, hematoma ni aneurismas. Ocupación parcial del lumen de la aorta ascendente y del arco aortico por contenido hipodenso, que impresiona no realzar compatible con trombo que mide aproximadamente 59 mm, ubicado a 28 mm de la raíz aórtica, que se extiende hasta el origen del tronco braquiocefálico, sólo adherido a la pared en su porción proximal. Como variante anatómica se observa origen común de tronco braquiocefalico y de arteria carótida común izquierda. Tronco de la arteria pulmonar de 29 mm de diámetro. Catéter venoso yugular derecho con extremo distal en aurícula derecha. Corazón de tamaño normal. Linfonodos mediastínicos de tamaño normal. Superficies pleurales y pericardio sin alteraciones. Leve derrame pleural bibasal. Árbol traqueo-bronquial principal permeable. Tubo traqueal a 38 mm de la carina. Pulmones adecuadamente insuflados, leve artefacto de movimiento respiratorio. Condensaciones bibasales, mayor a izquierda.

IMPRESIÓN DIAGNÓSTICA:
Trombo parcialmente obstructivo en arteria aorta ascendente y arco aórtico, finamente adherido a la pared aórtica, potencialmente vulnerable. Condensaciones bibasales, mayor a izquierda. Leve derrame pleural bibasal.